Hallazgos: Leve artefacto movimiento respiratorio en las bases. Examen con buena opacificación de la arteria pulmonar y sus ramas. No se observa defectos de llene en el árbol arterial pulmonar compatibles con trombos. Tronco de la arteria pulmonar de calibre normal, mide 28 mm de diámetro. Cámaras cardiacas de tamaño aumentado, a expensas de las aurículas, con relación VD/VI < 1. Restantes vasos mediastínicos sin alteraciones. Ateromatosis aortica. No se observa linfonodos mediastínicos aumentados de tamaño. Linfonodo calcificado hiliar derecho Superficies pleurales y pericardio sin alteraciones. Árbol traqueo-bronquial principal permeable. Secreciones traqueales. No se observa imágenes de condensación ni nódulos mayores de 5 mm. Nódulo calcificado de 4 mm adyacente a la cisura mayor derecha, benigno. Atelectasia de los segmentos basales de los lóbulos inferiores. Tiroides de tamaño aumentado, de contornos lobulados, con nódulos hiper e hipodensos, una con pequeña calcificación. Sonda de alimentación avanzada hasta el cuerpo gástrico. Fractura por aplastamiento del cuerpo vertebral de T12, con pérdida del alineamiento del muro posterior vertebral a este nivel. Acentuados cambios degenerativos de la columna dorsal. No se observa lesiones óseas infiltrativas.
Impresión: Examen sin evidencias de tromboembolismo pulmonar. Atelectasia parcial de lóbulos inferiores. Fractura por aplastamiento del cuerpo vertebral de T12. Bocio multinodular. Ateromatosis aórtica.